Informe de TC de tórax

Descripción de hallazgos:
El nódulo del segmento superior del lóbulo inferior derecho de atenuación mixta ha disminuido de tamaño en forma significativa, persistiendo solo una pequeña área de atenuación de 3 mm. de diámetro. Los restantes nódulos pulmonares no han variado. No se ha sumado otra imagen nodular. El árbol tráqueo bronquial principal se observa permeable. Las estructuras vasculares mediastínicas no presentan alteraciones. No se observa linfonodos mediastínicos aumentados de tamaño. Cámaras cardíacas de tamaño normal.